TC de tórax
Hallazgos: Árbol traqueo-bronquial principal permeable. Pulmones sin imágenes de condensación. Persisten los nódulos sólidos en el LSD de 6 mm (imagen 70) y en el LII (imagen 128), sin cambios. No han aparecido nuevos nódulos. Moderado enfisema centrolobulillar y paraseptal de predominio en lóbulos superiores, sin cambios significativos. Superficies pleurales y pericardio sin alteraciones. Corazón de tamaño normal. Grandes vasos mediastínicos de trayecto y calibre normales. No se observan linfonodos mediastínicos aumentados de tamaño. Esqueleto torácico sin lesiones traumáticas ni destructivas.
Impresión diagnóstica: Control de nódulos pulmonares, de naturaleza indeterminada, sin cambios respecto a estudio previo. Moderado enfisema paraseptal y centrolobulillar, sin cambios.